Descripción de hallazgos:
AORTA TORACICA Aorta torácica de calibre normal en todos sus segmentos. No se observan flap de disección pseudo aneurismas ni hematomas. 1.1 Grado de calcificación (0-3)* Aorta ascendente 1 Arco aórtico 1 Score de Agatston valvular aórtico 732 UA. 1.2 Mediciones raíz y aorta ascendente 1.2.1 Anillo valvular aórtico Diámetro máx de anillo 24,6mm. Diámetro min de anillo 20,7mm. Perímetro 7,08cm Área de anillo 4,09cm2 Válvula aortica tricúspide. Engrosamiento y calcificación de los velos, que limita la apertura sistólica. 1.2.2 Raiz aortica y aorta ascendente Porción sinusal: 29,7 x 28,6 x 28,1mm Unión sino tubular: 24,9mm Diámetro máximo aorta ascendente 26,6mm Altura CI - Anillo: 15,1mm Altura CD - Anillo. 19,6mm. 1.3 Arco aórtico Grado enfermedad ateromatosa 1 (0-3) Placas móviles no ulceradas: No 1.4 Angulo Mejor Proyección de trabajo aproximado CAU 7- RAO 14 AORTA ABDOMINAL Segmento abdominal de la aorta de calibre conservado y permeable. Leve cantidad de placas ateromatosas mixtas, algo mayores en segmento distal y bifurcación, sin estenosis significativas. Ramas principales de la aorta abdominal de calibre conservado y permeables. Presentan algunas placas ateromatosas mixtas que no determinan estenosis significativa. Diámetro min 13,2mm AAA: No Grado de calcio 1 Estenosis renal >50%: der/izq No. Accesos vasculares iliofemorales: DERECHO IZQUIERDO Diam min Calcio Tortuosidad Diam min Calcio Tortuosidad Iliaca común 8,1mm 1 0 8,7mm 1 0 Iliaca externa 6,0mm 0 0 5,6mm 0 0 Femoral común 5, 2mm 0 0 5,0mm 0 0 Acceso vasculares subclavios: Evaluación de arteria subclavia izquierda limitado por artefacto. DERECHA IZQUIERDO Diám min Calcio Tortuosidad Diám min Calcio Tortuosidad Art Subclavia 8,1mm 0 1 6,6mm 1 1 Art. Axilar 6, 9mm 0 0 6,3mm 0 0 DEFINICIONES Grado calcificación: 0=ausente, 1=leve, 2=moderado, 3=severo (anillo concéntrico) OTROS HALLAZGOS: Parénquima pulmonar sin imágenes de condensación ni nódulos pulmonares mayores de 6 mm. Leve enfisema paraseptal y centrolobulillar, predominante en lóbulos superiores. Aerobilia y trastorno de perfusión hepática. Quiste renal izquierdo de aspecto simple. Calcificaciones en vasos coronarios. Próstata con cambios post RTU.

Impresión:
Enfermedad cálcica valvular aórtica. Accesos iliofemorales permeables, sin estenosis ni ateromatosis significativas, de amplitud limite bajo en forma bilateral. Acceso vascular subclavio derecho impresiona de amplitud suficiente.